Tomografía computada de tórax

Hallazgos:
Tráquea y bronquios principales permeables. Traqueocele posterolateral derecho, que mide aproximadamente 14 mm en su diámetro mayor, sin signos de complicación. Pulmones adecuadamente insuflados, sin imágenes de condensación. No se observan nódulos pulmonares de aspecto sospechoso. Superficies pleurales sin alteraciones. Corazón de tamaño normal, sin derrame pericárdico. Grandes vasos mediastínicos permeables, de calibre conservado. Como variante anatómica, la arteria vertebral izquierda nace desde el cayado aórtico La arteria pulmonar mide 26 mm. No se observan linfonodos mediastínicos ni axilares aumentados de tamaño. Esqueleto torácico sin lesiones traumáticas ni infiltrativas evidentes.

Impresión diagnóstica:
Examen sin hallazgos patológicos.